Hallazgos: Árbol traqueo-bronquial principal permeable, con algunas bronquiectasias varicosas en lóbulos medio, superior izquierdo e inferior derecho. Engrosamiento bronquial difuso, especialmente en el lóbulo superior derecho. Nódulos centrolobulillares, la mayoría con distribución en "árbol en brote" en el lóbulo superior derecho, los que tienden a confluir y formar pequeños focos de relleno alveolar en la periferia. Pequeño nódulo pulmonar de 3 mm en el segmento posterior del lóbulo superior izquierdo, inespecífico (73). Leve enfisema pulmonar de predominio centroacinar. Atelectasias subsegmentarias bibasales. Superficies pleurales y pericardio sin alteraciones. Corazón de tamaño normal, calcificación del anillo mitral y placas de ateroma calcificadas en arterias coronarias. Grandes vasos mediastínicos de trayecto y calibre normales. Aorta y vasos supra-aórticos con múltiples placas de ateroma calcificadas. Linfonodo paracardíaco derecho de 7 mm. No se observa linfonodos mediastínicos mayores de 10 mm. Cambios degenerativos en la columna dorso-lumbar, con leve disminución de altura cuerpos vertebrales dorsales medios. No se observa lesiones óseas infiltrativas. Bocio con múltiples nódulos bilaterales.
Impresión: Pequeños focos de relleno alveolar y extensa bronquiolitis infecciosa del lóbulo superior derecho. Pequeñas bronquiectasias bilaterales. Enfisema pulmonar. Ateromatosis aórtica y coronaria. Bocio multinodular.